Hallazgos:
Han aparecido tenues densidades centrolobulillares agrupadas en el segmento basal posterior del lóbulo inferior izquierdo. Tráquea y bronquios principales permeables. Estructuras vasculares mediastínicas de trayecto y calibre normales. Escasas placas calcificadas en las paredes aórticas. No se observa linfonodos mediastínicos aumentado de tamaño Catéter de quimioterapia con su extremo distal en vena cava superior. Corazón de tamaño normal. Pericardio fino.

Impresión:
Densidades centrolobulillares agrupadas en el lóbulo inferior izquierdo, posiblemente de naturaleza inflamatoria.